TC de tórax

Hallazgos:
Vía aérea principal permeable. Pulmones bien insuflados, sin imágenes de condensación ni nódulos. Imágenes densas lineales de aspecto residual en língula y lóbulo inferior izquierdo, sin cambios. Grandes vasos mediastínicos de trayecto y calibre conservados, con algunas placas de ateroma calcificadas parietales aórticas. Tronco de la arteria pulmonar de calibre normal. Ateromatosis cálcica aórtica y de arterias coronarias. Cámaras cardíacas de tamaño normal, con algunas calcificaciones en las arterias coronarias. Linfonodo paracardíaco derecho de 8 mm., sin variaciones. Reservorio de quimioterapia subcutáneo izquierdo con catéter con extremo distal en vena cava superior.

Impresión:
Examen sin variaciones respecto a estudio de enero de 2013.